Tomografía computada de tórax

Descripción de hallazgos:
Árbol tráqueo-bronquial principal permeable. Pequeño divertículo traqueal posterolateral derecho. Enfisema centrolobulillar en lóbulos superiores y paraseptal apical con adherencias pleurales. Condensación nodular en el lóbulo superior derecho 32 x 40 mm de diámetro, de bordes mal definidos, que genera distorsión bronquial y vascular adyacente. Nódulo pulmonar sólido de 6 mm en el segmento posterior del LSD (imagen 99) y de 4 mm subpleural en el segmento basal lateral del lóbulo inferior derecho (imagen 170). Atelectasias lineales basales. No se observa derrame pleural. Corazón de tamaño normal. No se observa derrame pericárdico. Aorta descendente proximal presenta dilatación de 41 mm. Calcificaciones aórticas y coronarias. Leve dilatación de una arteria bronquial hasta 2,4 mm, que en el eje del borde lateral derecho de la aorta descendente proximal. Resto de los grandes vasos mediastínicos de trayecto y calibre normal. No se observa adenopatías hiliares ni mediastínicas. Esqueleto sin lesiones infiltrativas. Pequeña calcificación subcutánea escapular derecha, inespecífica. Colelitiasis. Lesiones hipodensas hepáticas, algunas quísticas. Lesiones quísticas parapiélicas y corticales renales izquierdas. Calcificaciones pancreáticas.

Impresión:
Condensación nodular del lóbulo superior derecho, que puede ser de origen inflamatorio o neoplásico. Indispensable controlar en 6 - 8 semanas. Nódulo pulmonar en el lóbulo superior derecho, de naturaleza indeterminada. Enfisema pulmonar leve. Ateromatosis aórtica. Dilatación de aorta descendente.